Hallazgos:
Árbol traqueo-bronquial principal permeable. Pulmones adecuadamente insuflados, sin imágenes de condensación. Banda atelectásica subsegmentaria basal izquierda. Pequeños granulomas calcificados. No se observa derrame pleural. Corazón de tamaño normal. Grandes vasos mediastínicos de trayecto y calibre normales. Leve ateromatosis cálcica aórtica. Linfonodos mediastínicos de tamaño conservado. Esqueleto torácico sin lesiones.

Impresión diagnóstica:
Examen sin evidencias macroscópicas de diseminación neoplásica intratorácica.